HALLAZGOS:
Examen técnicamente adecuado, con buena opacificación de la arteria pulmonar y sus ramas. Artefacto de movimiento que limita la interpretación de las imágenes. Defectos de llene hipodensos compatibles con trombos de los segmentos superior y basales anterior, lateral y posterior del LID y segmento basal posterior, anteromedial y lateral del LII. Tronco de la arteria pulmonar de 28 mm de diámetro. Cámara cardíaca derecha ligeramente de mayor tamaño, asociado a horizontalización del tabique interventricular, sugerentes de sobrecarga ventricular derecha. Grandes vasos mediastínicos sin alteraciones. No se observan linfonodos mediastínicos aumentados de tamaño. Superficies pleurales y pericardio sin alteraciones. Árbol traqueo-bronquial principal permeable. Foco de condensación y vidrio esmerilado del segmento basal posterior y lateral del LID. Bandas atelectásica bibasales, del lóbulo medio y língula. No observo nódulos mayores de 4 mm. Esqueleto torácico sin lesiones traumáticas ni infiltrativas evidentes.

IMPRESIÓN DIAGNÓSTICA:
Tromboembolismo pulmonar agudo multisegmentario bilateral, con algunos signos de sobrecarga del ventrículo derecho. Foco de condensación del lóbulo inferior derecho sugerente de infarto pulmonar. Blandas atelectásicas basal izquierda, lóbulo medio y língula.